Descripción de hallazgos:
Árbol tráqueo-bronquial principal permeable. Tubo endotraqueal con su extremo a 5 cm de la carina. Persiste derrame pleural laminar bilateral. Focos de condensación en lóbulos inferiores de similar cuantía. Línea venosa en vena cava superior. Sonda nasogástrica y enteral avanzada hasta estómago. Vasos mediastínicos sin alteraciones. No se observan adenopatías. Corazón de tamaño normal. No se observa derrame pericárdico.

Impresión:
Condensación en ambos lóbulos inferiores, asociados a derrame pleural laminar bilateral, sin cambios significativos respecto a examen previo.